Hallazgos:
Examen técnicamente adecuado, con buena opacificación de la arteria pulmonar y sus ramas. No se observa defectos de llene en el árbol arterial pulmonar compatibles con trombos. Tronco de la arteria pulmonar de 24 mm de diámetro. La aorta ascendente mide 24 mm. de diámetro. Cámaras cardiacas de tamaño conservado, con relación VD/VI < 1. Grandes vasos mediastínicos de disposición normal.. No se observan linfonodos mediastínicos aumentados de tamaño. Superficies pleurales y pericardio sin alteraciones. Árbol traqueo-bronquial principal permeable. Leve prominencia del timo. Pulmones adecuadamente insuflados, sin imágenes de condensación ni nódulos mayores a 4 mm. Esqueleto torácico sin lesiones traumáticas ni infiltrativas evidentes. Nódulo tiroideos hipodensos bilaterales, los cuales pueden caracterizarse de mejor manera con ultrasonido.

Impresión:
Examen sin evidencias de tromboembolismo pulmonar.